Tomografía computada de tórax
Descripción de hallazgos: Árbol tráqueo-bronquial principal permeable. Grandes vasos mediastínicos de trayecto y calibre normal. Placas calcificadas en las paredes aorticas. Cateter yugular derecho con su extremo distal en vena cava superior. Nódulo de 4,5 mm en el segmento apical del LSD. Nódulo de 2 mm en el segmento apicoposterior del LSI. Nódulo de 3 mm en el segmento apicoposterior del LSI. Nódulo de 3 mm en el segmento anterior del LSD. Nódulo de 3,7 mm en el segmento basal posterior del LID Nódulo de 3 mm en el segmento superior del LID. Pequeño granuloma calcificado de 3 mm en el segmento posterior del LSD. No se observa derrame pleural. No se observa linfonodos mediastínicos aumentados de tamaño. Corazón de tamaño normal.
Impresión: Pequeños nódulos pulmonares de naturaleza indeterminada.